HALLAZGOS:
Árbol tráqueo-bronquial principal permeable. Grandes vasos mediastínicos de trayecto y calibre normal. Calcificaciones aorticas y coronarias. Pulmones bien insuflados, sin imágenes de condensación ni nódulos. No se observa derrame pleural. No se observa linfonodos mediastínicos aumentados de tamaño. Corazón de tamaño normal.

IMPRESIÓN DIAGNÓSTICA:
Examen sin evidencia de diseminación a tórax. INFORME PACIENTE PROTOCOLO SEGÚN RECIST V 1.1 LESIONES TARGET No. LESIONES NO TARGET No. LESIONES NUEVAS No.